TC de tórax
Hallazgos: Disminución de volumen del pulmón derecho. Aumento de densidad y pérdida de la definición del contorno del hilio pulmonar derecho, ¿masa?. Bandas atelectásicas basales izquierdas. No se observa neumotórax ni derrame pleural. Silueta cardiomediastínica de tamaño no valorable. Catéter yugular izquierdo con extremo distal insinuado tronco venoso braquiocefálico izquierdo. Prótesis humeral derecha. Se sugiere complementar estudio con tomografía computada tórax con contraste para mejor caracterización.